INFORME DE TC DE TÓRAX

DESCRIPCIÓN DE HALLAZGOS:
Se logra adecuada opacificación de arteria pulmonar y sus ramas segmentarias. Existen defectos de llenado luminales ocupando las arterias para todos los segmentos excepto el segmento medial del lóbulo medio y lingular superior. Arteria pulmonar a nivel de la bifurcación mide 26 mm. Cámaras cardiacas de tamaño normal, con relación VD/VI mayor a 1, con desviación septal. Calcificaciones de los planos valvulares. Grandes vasos mediastínicos de trayecto y calibre normales, con placas de ateroma calcificadas parietales. Árbol tráqueo-bronquial principal permeable. Pulmones regularmente insuflados, sin imágenes de condensación. Atelectasias subsegmentarias bibasales. No se observa derrame pleural. No se identifica linfonodos mediastínicos mayores de 10 mm. Importante herniación del fondo gástrico a la cavidad torácica. Cambios degenerativos de la columna dorsal.

IMPRESIÓN:
TEP masivo bilateral, con signos de sobrecarga ventricular derecha. Enfermedad ateromatosa de la aorta torácica y sus ramas cervicales. Hernia hiatal por deslizamiento. Espondilosis dorsal. NOTA: Los hallazgos se ponen en conocimiento de medico tratante de Servicio de Urgencias.